INFORME DE TC DE TÓRAX
HALLAZGOS: Derrame pleural bilateral de moderada cuantía. Imágenes de condensación en los segmentos basales de ambos lóbulos inferiores, posiblemente por fenómenos atelectásicos pasivos, secundarios al derrame. También se observa unas bandas atelectásicas en el lóbulo superior izquierdo. Árbol tráqueo-bronquial principal permeable. No se observa linfonodos mediastínicos aumentados de tamaño. Dos sondas transesofágicas con su extremo distal en estómago y otro aparentemente avanzado hasta duodeno.